Hallazgos:
Vía aérea principal permeable. Densidades reticulares en el aspecto posterior de los lóbulos inferiores, que persisten en adquisición en prono. Nódulo pulmonar calcificado de 3 mm en el segmento superior del LID (imagen 145), benigno. Nódulo pulmonar de 3 mm en la língula (imagen 164). No se observa condensaciones ni derrame pleural. Pleura y pericardio sin alteraciones evidentes. Grandes vasos mediastínicos de calibre y trayecto conservado. Corazón de tamaño normal. No se observa linfonodos mediastínicos aumentados de tamaño. Esqueleto torácico sin lesiones traumáticas ni infiltrativas.

Impresión:
Pequeño nódulo pulmonar lingular de naturaleza indeterminada. Retículo subpleural bibasal, que puede traducir mínima fibrosis.